Hallazgos:
Árbol traqueo-bronquial principal permeable. No se observan imágenes de condensación. Dos pequeños nódulos pulmonares de 6 y 5 mm en los segmentos basales posteriores derecho e izquierdo respectivamente (imagen 255 y 275). No se observan otros nódulos pulmonares mayores de 3 mm. Superficie pleural y pericardio sin alteraciones. Grandes vasos mediastínicos de calibre y trayecto normales. Corazón de tamaño normal. Escasas calcificaciones en arteria descendente anterior. No se observan adenopatías mediastínicas. Esqueleto torácico sin lesiones de aspecto destructivo ni infiltrativo evidentes Pequeño nódulo en el plano dermo-epidérmico de la región pectoral derecha de 8 mm.

Impresión:
Pequeños nódulos pulmonares, indeterminados. Ateromatosis coronaria.